TC de tórax
Hallazgos: Examen técnicamente adecuado, con buena opacificación de la arteria pulmonar y sus ramas. No se observan defectos de llene en el árbol arterial pulmonar compatibles con trombos. Tronco de la arteria pulmonar de 32 mm de diámetro. Cámaras cardíacas con relación VD/VI < 1. Grandes vasos mediastínicos de trayecto normal. Ateromatosis calcificada aórtica y de vasos supraaórticos. Adenopatías paratraqueales bajas, prevasculares perihiliar izquierda, esta última de hasta 14 mm en su eje menor. Superficie pleural y pericárdica sin alteraciones relevantes. Tráquea y bronquios principales permeables. Enfermedad pulmonar difusa caracterizada por áreas de retículo bilaterales sin una clara distribución y algunas bronquiolectasias por tracción de predominio periférico. Engrosamiento del intersticio pulmonar liso bilateral. Patrón en mosaico con áreas de vidrio esmerilado bilateral parcheadas, áreas de oligohemia y prominencia de los vasos arteriales pulmonares bilaterales. Se observan focos de condensación pulmonar. Hernia diafragmática posterior izquierda. Esqueleto torácico sin lesiones de aspecto agresivo. Aumento de tamaño tiroideo con prominencia del lóbulo tiroideo derecho que desvía el trayecto de la tráquea a izquierda.
Impresión: Examen sin evidencias de tromboembolismo pulmonar. Signos de hipertensión pulmonar. Patrón en mosaico que sugiere una causa vascular. Enfermedad pulmonar difusa fibrosante de tipo no UIP. Adenopatías mediastínicas, de aspecto inespecífico. Hernia diafragmática. Aumento de tamaño tiroideo con prominencia del lóbulo derecho.